Tomografía computada de tórax

Descripción de hallazgos:
Persiste la imagen nodular del LM, de aproximadamente 7 mm de diámetro, sin cambios significativos. Su contorno es irregular. Han desaparecido las opacidades pulmonares en vidrio esmerilado. Enfisema centrolobulillar de distribución predominante en lobulos superiores, asociado a densidades reticulares centrales y periféricas y escasas bronquiolectasias por tracción. Tronco de la arteria pulmonar de calibre normal. No se observa linfonodos mediastinicos aumentados de tamaño. Corazón de tamaño normal. Stent coronarios. Aorta de trayecto y calibre normales.

Impresión diagnóstica:
Enfisema centrolobulillar y densidades reticulares en lobulos superiores, compatible con enfermedad pulmonar intersticial asociada a tabaco. Nodulo solido del LM de naturaleza indeterminada, estable en tamaño. Se sugiere mantener en control por su contorno irregular.